Tomografía computada de tórax
Hallazgos: Árbol tráqueo-bronquial principal permeable. Grandes vasos mediastínicos de trayecto y calibre normal. Pulmones bien insuflados, sin imágenes de condensación. Pequeños nódulos menores de 3 mm, algunos de los cuales no eran evidentes en estudio anterior No se observa derrame pleural. Las adenopatías hiliares y mediastínicas han aumentado de tamaño al comparar con examen anterior. Corazón de tamaño normal.
Impresión: Aumento de tamaño de las adenopatías hiliares y mediastínicas. Pequeños nódulos pulmonares que impresionan en el mismo contexto de la sarcoidosis.